Tomografía computada de tórax
Hallazgos: Traquea y bronquios principales permeables y de calibre conservado. Enfisema pulmonar centro lobulillar y paraseptal. En los lóbulos superiores también se observan tenues opacidades nodulares centro lobulillares. Nódulo de 5 mm. en el segmento anterior del lóbulo inferior derecho. Nódulo no mayor de 3 mm. en el segmento apico posterior del lóbulo superior izquierdo. Opacidades nodulares en la cisura menor a derecha y mayor a izquierda. No se observan focos de condensación. Superficies pleurales normales. Grandes vasos de configuración y calibre conservado. Corazón de tamaño normal. No se observa linfonodos hiliares o mediastínicos aumentados de tamaño. Glándula tiroides sin alteración. Glándulas suprarrenales normales.
Impresión: Pequeños nódulos pulmonares de aspecto tomográfico indeterminado. Enfisema pulmonar. Signos de bronquiolitis respiratoria.